Hallazgos:
Árbol traqueo-bronquial principal permeable. No se observan imágenes de condensación. Nódulo calcificado de 5 mm en el segmento posterior del lóbulo superior derecho y otro subpleural basal izquierdo de 6 mm. Finas bandas atelectásicas bibasales y del lóbulo medio. No se observa derrame pleural. Pericardio sin alteraciones. Corazón de tamaño normal. Grandes vasos mediastínicos de calibre normales. Ateromatosis calcificada aórtica y supra aórtica. No se observan linfonodos mediastínicos aumentados de tamaño. Esqueleto torácico sin lesiones óseas infiltrativas ni destructivas, en particular no se observan fracturas costales. Suturas metálicas esternales. Incidentalmente se observa hígado de contornos nodulares, con aumento de los planos cisurales, reflejando daño hepático crónico. Además se observa bazo aumentado de tamaño y signos de hipertensión portal caracterizados por presencia de múltiples varices periesplénicas.

Impresión:
Finas bandas atelectásicas bibasales y lóbulo medio. Ateromatosis calcificada aórtica y supra aórtica. Incidentalmente se observan signos de daño hepático crónico asociado a esplenomegalia e hipertensión portal.